Informe de TC de tórax

Hallazgos:
Árbol traqueo-bronquial principal permeable. Impactaciones mucosas en la vía aérea distal del lóbulo superior derecho. No se observan imágenes de condensación ni nódulos Atelectasias en banda en el segmento medial del lóbulo medio e inferior lingular. Superficie pleural y pericárdica sin alteraciones. Corazón de tamaño normal. Grandes vasos mediastínicos de calibre y trayecto normales. Falta de representación de la vena yugular interna derecha, sugerente de trombosis crónica. Persiste lesión quística en el mediastino anterior, sin cambios. No se observan adenopatías. No se identifican lesiones óseas de aspecto agresivo. Ascenso diafragmático izquierdo y hernia diafragmática posterior derecha, con contenido adiposo, sin cambios.

Impresión:
Examen sin evidencia de diseminación.